Informe de TC de tórax
Hallazgos: Árbol traqueo-bronquial principal permeable. Opacidades en vidrio esmerilado bilaterales peribroncovasculares, asociadas a engrosamiento septal interlobulillar y axial liso, de leve menor magnitud que en el examen previo. Atelectasias de los segmentos posteriores de lóbulos inferiores, de menor cuantía. Atelectasia subsegmentaria en el lóbulo medio. Moderado derrame pleural bilateral mayor a derecha, de leve menor cuantía. Leve derrame pericárdico. Adenopatía paratraqueal inferior derecha de 12 mm y adenopatía hiliar derecha de 14 mm, ambas de similar mayor tamaño que en estudio previo. Alteración difusa del esqueleto torácico descrita previamente, sin cambios. Leve a moderada cantidad de líquido peritoneal en el hemiabdomen superior. El resto del examen no muestra nuevos hallazgos de relevancia que consignar.
Impresión: Signos de edema pulmonar y moderado derrame pleural bilateral, de leve menor magnitud que en el examen previo. Adenopatías paratraqueal e hiliar derechas, inespecíficas, sin cambios. Leve derrame pericárdico.